Informe de TC de tórax

Hallazgos:
Árbol traqueo- bronquial permeable. Se mantiene sin variación significativa la distorsión de arquitectura pulmonar, con disminución de volumen del pulmón derecho, bronquiectasias varicosas y quísticas del lóbulo superior derecho, así como las opacidades pleuropulmonares retráctiles y del segmento superior del lóbulo inferior derecho, de aspecto secuelar. Algunos nódulos calcificados bilaterales. Persiste la mayoría de las numerosas pequeñas opacidades nodulares centrolobulillares, que predominan en lóbulo inferior derecho y exhiben morfología de "arbol en brote", habiendo disminuido levemente solo en el segmento superior del lóbulo inferior izquierdo No se han agregado focos de condensación. No se identifica derrame pleural. Pericardio sin alteraciones. Signos sugerentes de bronquiolitis constrictiva. Corazón de tamaño normal. Placas calcificadas en arterias coronarias. Arteria pulmonar dilatada de 33 mm. Aorta torácica de calibre normal. No se observa linfonodos mediastínicos aumentados de tamaño. Esqueleto torácico sin lesiones de aspecto agresivo. Se ha retirado el catéter yugular derecho. Densidad hepática 55 UH en promedio, en control actual.

Impresión:
Cambios de aspecto secuelar y bronquiectasias del pulmón derecho, sin cambios. Pequeños nódulos centrolobulillares bilaterales, que no han variado significativamente. Signos sugerentes de bronquiolitis constrictiva. Dilatación del tronco de la arteria pulmonar. Ateromatosis de vasos coronarios.